HALLAZGOS:
Vía aérea principal permeable. Leve engrosamiento de paredes bronquiales a derecha. Ascenso de la cúpula diafragmática izquierda, lo que determina atelectasia parcial de língula y lóbulo inferior. Nódulo cavitado en el segmento medial del lóbulo medio, de menor tamaño que en examen previo, mide en su eje mayor 20 mm y previamente medía 25 mm. Otro nódulo sólido cavitado en el segmento basal anterior del lóbulo inferior derecho, de 7 mm, de similar tamaño, con mayor cavitación. Los nódulos del lóbulo inferior izquierdo no son visibles debido a atelectasia. Nódulo pulmonar paracardíaco izquierdo de aproximadamente 36 mm, de centro levemente hipodenso, previamente medía 27 mm. Ha aparecido nódulos de 2 mm en el segmento basal anterior del lóbulo inferior derecho (158), segmento anterior del lóbulo superior izquierdo (97) y en la língula (112). Sin derrame pleural. Grandes vasos mediastínicos permeables y de calibre normal. Catéter yugular derecho con extremo en vena cava superior. Corazón de tamaño normal, sin derrame pericárdico. Linfonodos menores de 10 mm. Sin lesiones óseas de carácter agresivo.

IMPRESIÓN DIAGNÓSTICA:
Aumento de tamaño de nódulo pulmonar lingular y aparición de pequeños nódulos pulmonares. Disminución de tamaño del nódulo cavitado del lóbulo medio. Atelectasia basal izquierda.